Hallazgos:
Árbol traqueobronquial permeable. Dilatación bronquial focal en la língula. No se observan focos de condensación ni nódulos mayores de 4 mm. Mínimo enfisema paraseptal en lóbulo superior derecho. Retículo intralobulillar en la periferia del lóbulo medio y de los lóbulos inferiores. Corazón de tamaño normal. Calcificaciones coronarias. Dilatación de la aorta ascendente hasta 42 mm. Ateromatosis cálcica aórtica. Superficies pleurales y pericardio sin alteraciones. Linfonodos mediastínicos de tamaño normal. Pequeño foco esclerótico en la plataforma vertebral superior del cuerpo L1, que puede corresponder a un foco de enostosis.

Impresión:
Retículo intralobulillar periférico en lóbulo medio y lóbulos inferiores, que puede estar en el contexto de fenómenos fibróticos iniciales. Dilatación de aorta ascendente. Mínimo enfisema pulmonar. Ateromatosis cálcica aorto-coronaria.